TC DE TÓRAX

HALLAZGOS:
Nódulos calcificados en el lóbulo superior izquierdo y opacidades lineales de aspecto cicatriciales en este mismo lóbulo. Granuloma calcificado en la língula y en lóbulo medio. No se observan focos de condensación. No se observa derrame pleural. Grandes vasos de configuración y calibre conservado. Corazón de tamaño normal. No se observa linfonodos hiliares o mediastínicos aumentados de tamaño. No se identifican lesiones óseas.

IMPRESIÓN:
Examen sin hallazgos sugerentes de diseminación secundaria intra torácica.